Tomografía computada de tórax

Hallazgos:
Válvula aórtica tricúspide con velos finos no calcificados. Raíz aórtica de calibre normal, origen de coronarias permeables sin engrosamientos. Aorta ascendente tubular de 23 mm, sin engrosamientos parietales. Arco aórtico de calibre normal con origen convencional de los troncos supraaórticos. Arteria braquiocefálica, ambas carótidas proximales al igual que las arterias vertebrales son permeables, sin áreas de estenosis ni dilataciones aneurismáticas, tampoco se observa engrosamiento parietal. Ambas arterias subclavias presentan pequeño calibre difuso, no se demostró estenosis focales. Aorta ascendente torácica de calibre normal. Tronco de ramas principales de arteria pulmonar de calibre normal sin engrosamientos parietales. Se observa una costilla cervical derecha.

Impresión:
Ausencia de cambios inflamatorios de las paredes vasculares en especial no se observa alteraciones en troncos supraaórticos. Estenosis difusa subclavia bilateral, sin variación. Costilla cervical derecha. En controles futuros se sugiere angioRM.